Informe de TC de tórax

ANTECEDENTES CLÍNICOS: Sepsis foco no precisado. HALLZGOS: Artefactos de movimiento que degradan la calidad de la imagen. Vía aérea principal permeable. Moderado enfisema centrolobulillar y paraseptal. No se identifica focos de condensación ni nódulos de aspecto sospechoso. No hay derrame pleural ni pericárdico. Corazón de tamaño normal. Grandes vasos del medastino de calibre normal, permeables. Ateromatosis aortocoronaria. Linfonodos mediastínicos de tamaño normal. Esqueleto torácico sin lesiones destructivas.

Impresión diagnóstica:
Moderado enfisema pulmonar. Ateromatosis aortocoronaria.